TC de tórax

Hallazgos:
Tubo endotraqueal ubicado a 46mm de la carina. Secreciones traqueobronquiales. Árbol traqueobronquial principal permeable. Leve derrame pleural bilateral. Atelectasias subsegmentarias basales posterior en ambos lóbulos inferiores. No se han agregado focos de condensación ni lesiones nodulares pulmonares. Corazón de tamaño normal. Pericardio sin alteraciones. Tronco de la arteria pulmonar no ha variado de tamaño. Ateromatosis aortocoronaria, sin cambios. Se ha instalado catéter venoso epicutáneo izquierdo con extremo distal ubicado en la unión cavoatrial. No se identifican colecciones en el mediastino. No es visible neumomediastino en la actualidad. Leve edema de la grasa periesofágica superior. No se han agregado adenopatías en mediastino. Edema de la partes blandas del cuello en tejido celular subcutáneo y plano músculo aponeurótico. Tubo de drenaje visible. No se han agregado lesiones óseas destructivas. Resto sin cambios.

Impresión diagnóstica:
No se observan neumomediastino ni colecciones mediastínica en el presente estudio. Se ha agregado leve derrame pleural bilateral. Edema de las partes blandas en cuello visible. Resto sin variación que consignar.